Hallazgos: Traquea y bronquios permeables y de calibre normal. Ha aumentado levemente el compromiso intersticial en la mitad superior de ambos pulmones con mayor reticulación y tenues opacidades en vidrio esmerilado que se observan en las mismas zonas previamente alteradas. En la mitad inferior las alteraciones intersticiales no presentan variaciones. No se observan focos de consolidación. La aorta ascendente mide 37 mm. y la descendente 28 mm. El tronco de la arteria pulmonar principal mide 35 mm. Corazón sin variaciones. Hernia hiatal por deslizamiento. Linfonodos mediastínicos de tamaño normal.
Impresión diagnóstica: Signos de leve progresión radiológica de su enfermedad intersticial. Aumento de calibre de la arteria pulmonar. Hernia hiatal por deslizamiento.